Informe de TC de tórax
Hallazgos: Compromiso de conciencia, control insuficiencia respiratoria, daño hepático descompensado. Se cuenta con tomografía del 2 de agosto. Hallazgos. Vía aérea principal permeable. Tubo traqueal a 22 mm de la carina. Atelectasia completa de los lóbulos inferiores y parcial de los segmentos posteriores de los lóbulos superiores. Se han resuelto los focos de condensación bilaterales pero han aparecido pequeñas opacidades alveolares peribroncovasculares en el lóbulo medio. Derrame pleural bilateral moderado, no loculado. No se observa neumotórax. Grandes vasos mediastínicos permeables y de calibre normal. Corazón sin cambios. Se instalado catéter central de inserción periférica izquierdo con extremo distal en vena cava superior. No se observan adenopatías ni lesiones óseas. Resto sin cambios.